TC de tórax

Hallazgos:
Vía aérea principal permeable. No se observan focos de condensación. Nódulos periféricos en lóbulos superiores de hasta 4 mm, sin cambios. No se observa derrame pleural. Grandes vasos mediastínicos de calibre conservado, con algunas calcificaciones parietales. Corazón de tamaño normal. Linfonodos mediastínicos de tamaño normal. Masa con densidad de tejido adiposo de similares dimensiones con respecto a examen previo (74 x 83 mm), que compromete la región apical del hemitórax y mediastino superior derecho, de contornos bien definidos e imágenes lineales finas de mayor densidad, sugerentes de tabiques. Esqueleto torácico sin lesiones traumáticas ni infiltrativas evidentes.

Impresión diagnóstica:
Lesión lipomatosa pleuromediastínica derecha, sin cambios significativos. Ateromatosis cálcica aórtica.